TC DE TÓRAX

HALLAZGOS:
Vía aérea principal permeable. Leve retículo subpleural hacia ambas bases, acompañado de algunas bronquioloectasias por tracción y vidrio esmerilado. No se identifica panal. Pequeñas atelectasias lineales bibasales. Nódulo triangular de 5 mm la base izquierda, benigno. Superficies pleurales y pericardio sin alteraciones. Corazón de tamaño normal. Grandes vasos mediastínicos de calibre y trayecto normales. No se observa linfonodos mediastínicos mayores a 10 mm de diámetro menor. Esqueleto torácico sin alteraciones traumáticas ni destructivas, ni infiltrativas evidentes.

IMPRESIÓN:
Signos de enfermedad intersticial pulmonar inicial asociado a colagenopatía.